Hallazgos: Árbol traqueo-bronquial principal permeable. Leve dilatación bronquial cilíndrica en los lóbulos inferiores. Pulmones sin imágenes de condensación ni nódulos. Superficies pleurales y pericardio sin alteraciones. Corazón de tamaño normal. Grandes vasos mediastínicos de trayecto y calibre normales. Algunas placas de ateroma no calcificadas parietales aórticas. No se observan linfonodos mediastínicos aumentados de tamaño. Esqueleto torácico sin lesiones de aspecto agresivo.
Impresión diagnóstica: Examen sin hallazgos sugerentes de diseminación en el tórax de primario conocido.